TC DE TÓRAX
HALLAZGOS: Moderado enfisema pulmonar, de distribución centrolobulillar y paraseptal, heterogéneo predominio lóbulos superiores, asociado a elementos de fibrosis cortical en lóbulos inferiores. Opacidad nodular irregular con broncograma aéreo, que mide aproximadamente 15 por 7 mm, y no presentan variaciones significativas en su tamaño o en su densidad con respecto a tomografía previa (Imagen 46). Superficies pleurales, pericardio sin alteraciones. Corazón y vasos mediastínicos de calibre y trayecto normal, calcificación severa de arterias coronarias. Aorta y arteria pulmonar de calibre normales. No hay derrame pleural ni pericárdico. Linfonodos mediastínicos de tamaño límite hasta 9 mm, con una calcificaciones puntiformes, que no han variado. En imagen de abdomen superior destaca múltiples calcificaciones sobre proyectadas a la cabeza pancreática.
IMPRESIÓN: Nódulo pulmonar irregular del lóbulo superior izquierdo, que permanece estable tamaño, se sugiere mantener en control. Enfisema asociado a bronquiolitis respiratoria con fibrosis, sin cambios significativos. Calcificación coronaria severa. Calcificaciones pancreáticas, se sugiere estudiar dirigidamente.